Tomografía computada de tórax

Hallazgos:
Sospecha de tromboembolismo pulmonar. Hallazgos. Adecuado contraste de la arteria pulmonar . Dilatación y extensos defecto de llenado que comprometen la rama principal derecha de la arteria pulmonar, con extensión a ramas lobares y segmentarias y en la rama interlobar izquierda, también con extensión a ramas segmentarias, compatibles con trombos. El tronco arterial pulmonar de calibre normal. Corazón de tamaño conservado, con adecuada relación entre sus cámaras. No se observa derrame pericárdico. Aorta permeable y de calibre normal. No se observa adenopatías mediastínicas. Mínimo derrame pleural derecho. Vía aérea principal permeable. Focos de condensación periféricos de morfología triangular, con base pleural en el segmento lateral del lóbulo medio, lingular inferior y segmento basal anteromedial del lóbulo inferior izquierdo. Vidrio esmerilado en los segmentos basal lateral y posterior del lóbulo inferior derecho. No se observa lesiones óseas de carácter destructivo.

Impresión:
Extenso tromboembolismo pulmonar agudo central bilateral, sin signos de sobrecarga ventricular derecha. Focos de condensación bilaterales y vidrio esmerilado en el lóbulo inferior derecho, que por sus características, son compatibles con áreas de infarto - hemorragia pulmonar. Mínimo derrame pleural derecho.